Informe de TC de tórax

Antecedentes clínicos:
Síndrome aórtico agudo, síndrome de Marfan, hospitalización reciente por neumomediastino.

Hallazgos:
Aorta torácica permeable y de calibre normal, no se observa flap de disección, hematoma intramural ni cambios inflamatorios perivasculares. Cámaras cardíacas de tamaño normal. Tronco arterial pulmonar y sus ramas principales permeables y de calibre conservado. No se observa derrame pleural ni pericárdico, tampoco adenopatías. Vía aérea principal permeable. No se observa focos de condensación ni nódulos pulmonares. No se observa neumotórax ni neumomediastino. Esqueleto torácico sin lesiones de carácter agresivo.

Impresión diagnóstica:
Sin hallazgos patológicos.